Tomografía computada de tórax
Antecedentes clínicos: Shock séptico severo.
Hallazgos: Tubo traqueal bien situado. Han aumentado las opacidades nodulares centrolobulillares y peribronquiales con en vidrio esmerilado y relleno alveolar sin focalización definida, aunque el compromiso es mayor en las regiones medias y superiores. Hacia la regiones inferiores se observa atelectasia de los lóbulos inferiores y derrame pleural de leve mayor cuantía que en estudio anterior. Aorta torácica y arteria pulmonar calibre conservado. No se observan imágenes de trombo en la circulación pulmonar. Corazón sin cambios. Prótesis valvular mitral. Linfonodos mediastínicos normales. Sonda enteral insinuada en la cámara gástrica. Estructura ósea sin lesiones destructivas o infiltrativas. Hepatomegalia. Líquido libre intraabdominal de mayor cuantía que en estudio previo. Edema de pared abdominal.
Impresión: Aumento de las opacidades pulmonares bilaterales con aspecto de un compromiso infeccioso. Atelectasia basal bilateral y derrame pleural de leve mayor cuantía en estudio anterior. Aumento del líquido libre intraabdominal. Resto del estudio sin variaciones.